Tomografía computada de tórax

Hallazgos:
Vía aérea principal permeable. No se observan focos de condensación. No se observa derrame pleural ni neumotórax. Grandes vasos mediastínicos de calibre normal. Corazón de tamaño normal. Linfonodos mediastínicos de tamaño normal. Linfonodos axilares y supraclaviculares izquierdos de hasta 16 mm.

Impresión:
Linfonodos axilares bilaterales y supraclaviculares izquierdos levemente aumentados de tamaño.